TC de tórax
Hallazgos: Árbol tráqueo-bronquial principal permeable. Grandes vasos mediastínicos de trayecto y calibre normal. Pulmones bien insuflados, sin imágenes de condensación. Patrón reticular, asociado con panal y bronquiectasias de distribución basal y periférica. No se observa derrame pleural. No se observa linfonodos mediastínicos aumentados de tamaño. Corazón de tamaño normal. Espondilosis dorsal.
Impresión: Enfermedad pulmonar difusa fibrosa de patrón consistente con UIP.